Informe de TC de tórax

Hallazgos:
Árbol traqueobronquial principal permeable No se observa condensación ni nódulos mayores a 4 mm. Superficies pleurales y pericardio sin alteraciones. Corazón de tamaño normal. Grandes vasos mediastínicos de trayecto conservado. Leve aumento de calibre de las ramas pulmonares principales. Calcificación parietal de la aorta. No se observan linfonodos mediastínicos aumentados de tamaño. Algunos linfonodos calcificados. Acuñamiento antero lateral izquierdo de vértebra L1 con esclerosis, sugerente de secuela traumática.

Impresión:
Sin imágenes sugerentes de diseminación secundaria. Ateromatosis cálcica de la aorta